TOMOGRAFÍA COMPUTADA DE TÓRAX
HALLAZGOS: Vía aérea principal permeable. Tenues opacidades en vidrio esmerilado pulmonares bilaterales de distribución en parche, asociadas a algunas áreas nodulares de relleno alveolar. Nódulos pulmonares derechos de hasta 6 mm. No se observa derrame pleural. Tronco de la arteria pulmonar de calibre normal. Aorta torácica elongada y tortuosa, aumentada de calibre en su porción descendente, alcanzando un diámetro máximo de 44 mm, con placas de ateroma mixtas y de superficie irregular. Corazón de tamaño conservado. Moderado derrame pericárdico. Calcificaciones en arterias coronarias. Linfonodos axilares, cervicales inferiores, supraclaviculares, mediastínicos pre vasculares, subaórticos, paratraqueales superiores e inferiores, subcarinales, retrocrurales, paracardíacos e hiliares izquierdos aumentados de tamaño hasta 18 mm. Imagen de partes blandas alargada en el aspecto lateral derecho del cuerpo vertebral T10, de 7 x 31 mm.
IMPRESIÓN: Adenopatías supraclaviculares, mediastínicas e hiliares bilaterales, que pudieran estar en el contexto de un síndrome linfoproliferativo. Opacidades en vidrio esmerilado pulmonares bilaterales, inespecíficas. Nódulos pulmonares derechos de naturaleza indeterminada. Moderado derrame pericárdico. Dilatación de aorta descendente. Ateromatosis cálcica aórtica y de arterias coronarias.